TOMOGRAFÍA COMPUTADA DE TÓRAX

HALLAZGOS:
Árbol tráqueo-bronquial principal de calibre conservado. Pulmones bien insuflados, sin imágenes de condensación ni nódulos mayores de 3 mm. Derrame pleural laminar a izquierda. No se observa linfonodos mediastínicos aumentados de tamaño. Arteria subclavia derecha de trayecto aberrante. Resto de grandes vasos mediastínicos de trayecto y calibre normal. Corazón de tamaño normal, sin derrame pericárdico. Cambios postquirúrgicos por cirugía de revascularización miocárdica. Aterosclerosis coronaria. Asas de sutura esternal sin evidencia de fractura.

IMPRESIÓN DIAGNÓSTICA:
Examen sin evidencia de compromiso neoplásico torácico. Derrame pleural izquierdo leve.